Tomografía computada de tórax
Descripción de hallazgos: Árbol traqueo-bronquial principal permeable. Pulmones adecuadamente insuflados, sin imágenes de condensación. Persiste opacidad nodular de 5.5 mm en el segmento basal lateral del lóbulo inferior izquierdo. Otra pequeña opacidad nodular es visible en LSI, también sin variaciones. Superficies pleurales y pericardio sin alteraciones. Corazón de tamaño normal. Grandes vasos mediastínicos de trayecto y calibre normales. No se observan linfonodos mediastínicos aumentados de tamaño. Esqueleto torácico sin lesiones traumáticas ni infiltrativas evidentes. Nódulo tiroideo izquierdo de similar tamaño que en estudio previo.
Impresión: Nódulo pulmonar izquierdo de naturaleza indeterminada, sin variación significativa en tamaño.